Tomografía computada de tórax
Hallazgos: Vía aérea principal permeable. No se observa condensaciones ni nódulos pulmonares de carácter sospechoso. No se observa derrame pleural. Grandes vasos mediastínicos permeables y de calibre normal. Corazón de tamaño normal. No se observa derrame pericárdico. Aumento de tamaño difuso de la glándula tiroides. Esqueleto torácico sin lesiones destructivas. Muy pequeña hernia hiatal por deslizamiento. Linfonodos mediastínicos e hiliares normales.
Impresión diagnóstica: Sin evidencias de diseminación secundaria. Bocio difuso.